Informe de TC de tórax

Hallazgos:
La aorta torácica es de trayecto conservado, presenta un aumento de calibre de su porción ascendente proximal, recuperando progresivamente su diámetro normal. Placas ateromatosas mixtas en todo su trayecto, que también están presentes en troncos supraaórticos, ostium de arteria subclavia izquierda, tronco celíaco, mesentérica superior, arterias renales y arterias coronarias. Medidas de la aorta: Segmento Medida (mm) Anillo valvular aórtico 25 Porción sinusal 35 Unión sino-tubular 30 Aorta ascendente proximal 43 x 45 Aorta ascendente distal 38 Arco aórtico transverso 33 Arco aórtico distal 27 Aorta descendente 27 Aorta infradiafragmática 23 Aorta a la altura del tronco celíaco 20 Aorta a la altura de la arteria mesentérica superior 18 Aorta a la altura de las arterias renales 18 Aorta infrarrenal 18 El tronco de la arteria pulmonar mide 27 mm de diámetro. Aumento de tamaño de la aurícula izquierda. Calcificaciones gruesas en el plano valvular mitral. Linfonodos mediastínicos de tamaño normal. Superficies pleurales y pericardio sin alteraciones. Árbol traqueo-bronquial principal permeable. Pulmones con opacidades bilaterales en vidrio esmerilado, de distribución parcheada, asociado a densidades reticulares bilaterales que predominan hacia la periferia de los lóbulos superiores y escasas bronquiolectasias por tracción. No se observa panalización. También se identifica un patrón de atenuación en mosaico bilateral, con menor número de estructuras vasculares en las áreas hipodensas, lo que sugiere atrapamiento aéreo. No se observan nódulos sospechosos. Esqueleto torácico sin lesiones de aspecto agresivo. Secuela de fractura de 9º arco costal derecho.

Impresión:
Dilatación de aorta ascendente. Ateromatosis aortocoronaria y de troncos supraaórticos. Enfermedad pulmonar difusa con signos de fibrosis, con patrón inconsistente con UIP, que puede ser secundaria a enfermedad de base o a fármacos.